Tomografía computada de tórax
Hallazgos: Tráquea y bronquios principales permeables. Enfisema paraseptal substancial y centrolobulillar confluente, de predominio en ambos lóbulos superiores, con bulas de hasta aproximadamente 4 cm de diámetro en el ápice del lóbulo superior derecho. Bandas atelectásicas bibasales. No se observan focos de condensación. Nódulo pulmonar sólido de bordes algo lobulados, que mide 7 mm, en el segmento lateral del LM (imagen 202). Múltiples y pequeños nódulos calcificados bilaterales de predominio subpleural, sin configurar un patrón perilinfático característico, posiblemente por la distorsión de la arquitectura pulmonar de base. Superficies pleurales sin alteraciones. Corazón de tamaño normal. Pericardio fino. Grandes vasos mediastínicos de calibre y trayecto conservado. Placas de ateroma calcificadas en el arco aórtico. Catéter venoso yugular derecho con su extremo distal en el tronco venoso braquicefálico derecho. No se observan linfonodos aumentados de tamaño. Linfonodos paratraquales, hiliares bilaterales y subcarinales con calcificaciones gruesas. Esqueleto torácico sin lesiones de aspecto agresivo. Moderados cambios degenerativos en la columna dorsal. En imágenes de cortes abdominales se observa el hígado de bordes romos, contornos levemente nodulares, con prominencia del caudado y atrofia del segmento IV. Lesiones exofíticas renales izquierdas de hasta 80 mm.
Impresión: Enfisema pulmonar severo. Múltiples y pequeños nódulos calcificados asociados a linfonodos mediastínicos e hiliares calcificados. Dentro del diagnóstico diferencial considerar neumoconiosis. Nódulo pulmonar en el lóbulo medio que se sugiere controlar en 6 meses. Ateromatosis aórtica. Algunos signos de daño hepático y lesiones exofíticas renales izquierdas.